Informe de TC de tórax
Hallazgos: Árbol traqueo-bronquial principal permeable. Pulmones sin imágenes de condensación. Aparición de nódulos pulmonares, los de mayor tamaño en segmento apical del lóbulo superior derecho 13 mm (imagen 47), 10 mm (imagen 86), de 15 mm (imagen 102), de 16 mm en segmento superior del lóbulo inferior derecho (imagen 182). Superficies pleurales y pericardio sin alteraciones. Cámaras cardíacas de tamaño conservado con relación VD/ VI menor a 1. Se identifica defecto de llene central compatible con trombo en segmento superior para el lóbulo inferior derecho. Grandes vasos mediastínicos de trayecto y calibre normales. Vena cava superior se observa permeable. Adenopatía mediastínica paratraqueal derecha de 11 mm. Esqueleto torácico sin lesiones traumáticas ni destructivas.
Impresión diagnóstica: Signos de tromboembolismo pulmonar agudo segmentario del lóbulo inferior derecho, sin signos de sobrecarga del VD. Nódulos pulmonares compatibles con implantes secundarios. Adenopatía mediastínica.